TC de tórax

Hallazgos:
Vía aérea central permeable. No se observa focos de condensación. Derrame pleural derecho moderado e izquierdo leve. La arteria pulmonar mide 33 mm. Calcificaciones parietales aórticas y en troncos supraaórticos. Corazón globalmente aumentado de tamaño. Calcificaciones en el anillo mitral. Leve cantidad de líquido pericárdico. Calcificaciones coronarias. Linfonodos mediastínicos menores de 10 mm. No se observa adenopatías hiliares ni axilares. Esqueleto torácico sin lesiones destructivas. Leve cantidad de líquido libre peritoneal perihepático y periesplénico.

Impresión diagnóstica:
Moderado derrame pleural derecho y leve a izquierda. Cardiomegalia. Ateromatosis aortocoronaria. Dilatación del tronco arterial pulmonar. Leve ascitis.